TC de tórax

Antecedentes clínicos:
Sarcoma supraclavicular. No se dispone examen previo para comparar.

Descripción de hallazgos:
Vía aérea principal permeable. No se observa focos de condensación ni nódulos pulmonares mayores a 5 mm de diámetro. Atelectasia parcial del lóbulo superior izquierdo. Pericardio fino. Corazón de tamaño normal. Extenso derrame pleural izquierdo y leve a derecha, no loculado, con densidad de agua, asociado a engrosamientos pleurales focales izquierdos. Gran masa de densidad de partes blandas en la zona axilar y pectoral izquierda que mide 12 x 5 x 15 cm aproximadamente en sus diámetros anteroposterior, transversal y longitudinal respectivamente, es de bordes lobulados y posee algunas imágenes hipodensas redondeadas en su interior, impresiona constituida por un conglomerado de adenopatías, comprime la vena subclavia izquierda. Esta masa compromete el esqueleto torácico ni infiltra la musculatura pectoral. Destacan las múltiples adenopatías axilares y cervicales bajas bilaterales, las más grande de ellas es de 38 mm de diámetro en ubicación axilar derecha. Linfonodos de la cadena mamaria interna izquierda de 11 mm y paracardíacos de hasta 17 mm. Tejido con densidad de partes blandas en el mediastino paratraqueal inferior izquierdo subaórtico y retrocrural bilateral, este último engloba la aorta descendente, sin comprometerla. Grandes vasos mediastínicos de trayecto normal, el tronco de la arteria pulmonar posee un diámetro de hasta 23 mm. Ateromatosis aorto-coronaria. Espondilosis dorsal. No se observan lesiones líticas ni destructivas en el esqueleto torácico. En las porciones visibles del abdomen destaca masa de densidad de partes blandas retroperitoneal y mesentérica, que envuelve la aorta infrarrenal, la vena mesentérica superior, la vena porta, la vena esplénica y los vasos renales. También se visualizan al menos dos cálculos vesiculares calcificados. Lesión focal hepática hipodensa de 8 mm en el segmento IV, posiblemente quiste. Imágenes focales hipodensas periféricas en el riñón izquierdo, . Líquido laminar en la gotiera parietocólica izquierda y perihepático. Signos de edema del tejido adiposo subcutáneo del brazo izquierdo.

Impresión diagnóstica:
Masa de densidad de partes blandas axilar y pectoral izquierda, asociada a múltiples adenopatías axilares, cervicales inferiores, mediastínicas y en cadena mamaria interna izquierda y masa retroperitoneal y mesentérica, según lo descrito, que puede corresponder a proceso linfoproliferativo. Derrame pleural bilateral extenso a izquierda y leve derecha. Engrosamiento pleural focal izquierdo. Ateromatosis aórtica-coronaria. Colecistolitiasis. Lesiones focales renales izquierdas, de naturaleza indeterminada.